Informe de TC de tórax

Hallazgos:
Tráquea y bronquios principales permeables. El nódulo descrito en estudio previo en lóbulo inferior izquierdo es apenas perceptible coma una opacidad de unos 2 mm en el segmento basal posterior del lóbulo inferior izquierdo. No se observa otros nódulos pulmonares- Area periférica de condensación, con disminución de volumen importante en el lóbulo superior derecho, de aspecto residual.. Moderado enfisema centrolobulillar de distribución preferente en lóbulos inferiores. No observo adenopatías mediastínicas. Corazón y grandes vasos de calibre y configuración habitual, calcificaciones en el arco aórtico. No hay derrame pleural ni pericárdico. Nódulo suprarrenal izquierdo de 1,5 cm, hipodenso, sugerente de un adenoma.

Impresión:
Diminuto pulmonar izquierdo, apenas perceptible en este control. Adenoma suprarrenal izquierdo. Enfisema pulmonar moderado.